Hallazgos:
Vía aérea central permeable. Dos nódulos sólidos de 4 y 5 mm en lóbulo medio y segmento basal lateral derecho (imágenes 185 y 229). No identifico focos de condensación, derrame pleural ni neumotórax. Corazón de tamaño normal, sin derrame pericárdico. Grandes vasos mediastinicos de trayecto y calibre normales. No identifico linfonodos mediastinicos ni axilares mayores a 10 mm. Dilatación de la vía biliar intra y extrahepática de hasta 10 mm. en hepático común, se afina progresivamente a distal, sin factor obstructivo evidente. Quistes renales. Lesión lipomatosa nodular adyacente al riñón izquierdo parcialmente visualizada con este examen. Diverticulos de colon no complicados.

Impresión:
Pequeños nódulos pulmonares derechos inespecíficos. Dilatación de la vía biliar y lesión nodular en relación al riñón izquierdo. Se sugiere estudiar si clínicamente se justifica.